Tomografía computada de tórax

Hallazgos:
Examen técnicamente adecuado, con buena opacificación de la arteria pulmonar y sus ramas. No se observan defectos de llene en el árbol arterial pulmonar compatibles con trombos. Tronco de la arteria pulmonar de 27 mm de diámetro. Cámaras cardiacas de tamaño conservado, con relación VD/VI < 1. Grandes vasos mediastínicos sin alteraciones. No se observan linfonodos mediastínicos aumentados de tamaño. Superficies pleurales y pericardio sin alteraciones. Árbol traqueo-bronquial principal permeable. Bronquiectasias y engrosamiento de la pared bronquial en forma difusa, con algunos nódulos hiperdensos en el interior de algunos bronquios distales, compatibles con impactaciones mucosas. Numerosos nódulos de distribución centrolobulillar, pequeños, de predominio en ambos lóbulos inferiores. En el segmento posterior del LID en disposición de árbol en brote. Moderado enfisema centrolobulillar de predominio hacia apical. No se observa focos condensación. Atelectasias subsegmentarias en el LSD y língula. Numerosas lesiones óseas osteoblasticas en todo el esqueleto visualizado compatibles con metástasis.

Impresión:
Examen sin evidencias de tromboembolismo pulmonar. Bronquiestasias, engrosamiento bronquial difuso e impactaciones mucosas compatibles con enfermedad de la vía aérea, asociado a numerosos nódulos centrolobulillares, algunos de disposición en árbol en brote, sugerentes de bronquiolitis infecciosa. Moderado enfisema. Metástasis óseas osteoblásticas múltiples.